TC de tórax

Hallazgos:
Árbol traqueo- bronquial principal permeable. Grandes vasos mediastínicos de calibre y trayecto conservados Leve enfisema pulmonar de predominio paraseptal bilateral de predominio en lóbulos superiores. No se observa focos de condensación ni nódulos pulmonares sospechosos. Pequeños nódulos de 3 mm en el segmento anterior del lóbulo superior derecho y lóbulo superior izquierdo (imágenes 155, 158 y 153). Extenso vidrio esmerilado pulmonar bilateral difuso asociado a leve patrón de atenuación en mosaico en los lóbulos inferiores. No se observa derrame pleural ni pericárdico No se observa adenopatías mediastínicas. Corazón de tamaño normal No se observan lesiones oseas torácicas destructivas.

Impresión:
Leve enfisema pulmonar bilateral. Vidrio esmerilado pulmonar difuso bilateral sugerente de enfermedad pulmonar relacionada al tabaco.